Informe de TC de tórax

Hallazgos:
Examen técnicamente adecuado, con buena opacificación de la arteria pulmonar y sus ramas. No se observan defectos de llene en el árbol arterial pulmonar compatibles con trombos. Actualmente no se observa el trombo en la rama para el segmento basal posterior derecho. Tronco de la arteria pulmonar de 29 mm de diámetro. Cámaras cardiacas de tamaño conservado, con relación VD/VI < 1. Aorta de calibre normal. Árbol traqueo-bronquial principal permeable. Aumento de grosor del intersticio axial y periférico en el pulmón derecho discretamente mayor en comparación con examen previo. Las masas descritas en lóbulo superior derecho y las adenopatías mediastínicas presentan importante disminución de tamaño con respecto a primera tomografía de agosto 2013 y no presentan cambios con respecto a ultimo examen de noviembre de este año. Persiste foco de vidrio esmerilado en el lóbulo superior izquierdo sin mayores cambios. Superficies pleurales sin alteraciones. Leve derrame pericárdico. Esqueleto torácico sin lesiones. Catéter de quimioterapia ubicado en tejido celular subcutáneo del hemitórax superior izquierdo con extremo distal en vena cava superior.

Impresión:
Examen sin evidencias de tromboembolismo pulmonar. Masas pulmonares sin variación respecto a estudio previo. Resto del examen sin cambios significativos.